INFORME DE TC DE TÓRAX

DESCRIPCIÓN DE HALLAZGOS:
Artefacto de movimiento y estudio en espiración. Tráquea y bronquios fuentes permeables. Traqueostomía bien situada con tubo endotraqueal a 38 mm de la carina. Pulmones hipoinsuflados. Destaca defecto del hemidiafragma derecho con ascenso de gran parte del hígado y algunas asas de colon derecho al tórax, condicionando marcada atelectasia del lóbulo inferior, lóbulo medio y parte del lóbulo superior ipsilateral. Focos de relleno alveolar heterogéneos periféricos en el lóbulo superior izquierdo. Neumotórax laminar derecho. Leve derrame pleural izquierdo. Grandes vasos de calibre conservado. Corazón de tamaño normal. Linfonodos mediastínicos de tamaño normal. Catéter venoso derecho con extremo insinuado en vena cava superior. Sonda enteral con extremo infradiafragmático. Tubo pleural derecho con extremo hacia el aspecto póstero-superior del espacio pleural. Fracturas conminutas de los arcos posteriores del 2° al 8° , con desplazamiento de algunos segmentos óseos hacia el pulmón ipsilateral.

IMPRESIÓN:
Gran hernia diafragmática derecha con ascenso hígado y colon derecho asociada a atelectasias secundarias. Focos de relleno alveolar periférico en el lóbulo súperior izquierdo. Neumotórax laminar derecho y leve derrame pleural izquierdo. Múltiples fracturas conminutas costales izquierdas.